TC de tórax
Hallazgos: Examen técnicamente adecuado, con buena opacificación de la arteria pulmonar y sus ramas. No se observa defectos de llene en el árbol arterial pulmonar compatibles con trombos. Tronco de la arteria pulmonar dilatado, mide 37 mm de diámetro. Dilatación de las cámaras cardiacas derechas. Grosor de la pared libre del VD de 4 mm. Pericardio sin alteraciones. Venas pulmonares pequeñas, permeables, Aorta permeable y de calibre normal. Tronco principales permeables en su origen. Placas ateromatosas calcificadas en el arco aórtico y aorta descendente. No se obtuvo representación de las venas yugular interna y braquiocefálica izquierdas y venosa, lo que puede corresponder a trombosis o a flujo enlentecido. Arterias bronquiales prominentes. Catéter venoso subclavio derecho con extremo distal insinuado en aurícula derecha. Adenopatías hiliares y mediastínicas estables. Derrame pleural bilateral, laminar a derecha y leve a izquierda, este último mayor que en estudio previo. Árbol traqueo-bronquial principal permeable. Engrosamiento parietal bronquial difuso. Enfermedad pulmonar intersticial difusa con gradiente ápico-basal, caracterizada por extenso panal, bronquiectasias por tracción y enfisema paraseptal, sin cambios. Disminución de las opacidades en vidrio esmerilado de los lóbulos superiores presentes en examen previo. Nuevo pequeño foco de relleno alveolar en el segmento lateral del lóbulo medio. No han aparecido nódulos sospechosos. Fractura con signos de consolidación en evolución del 2do arco anterior costal derecho, sin cambios Pequeños nódulos tiroideos hipodensos.
Impresión: Examen sin evidencias de tromboembolismo pulmonar. Signos de hipertensión pulmonar, sin cambios. Enfermedad pulmonar intersticial extensa con patrón UIP, sin cambios. Resolución de las opacidades en vidrio esmerilado de los lóbulos superiores y aparición de pequeño foco de relleno alveolar en el lóbulo medio. Leve derrame pleural bilateral, discretamente mayor a izquierda que en examen previo. Resto del estudio sin cambios significativos.